TC de tórax

Hallazgos:
Árbol traqueo bronquial principal permeable. Pulmones hipoinsuflados. No se identifican focos de condensación. Opacidades reticulares periféricas en las porciones declive de los lóbulos inferiores, probablemente por hipoventilación. Bandas atelectásicas subsegmentarias basales izquierdas. No se identifican nódulos pulmonares. Superficies pleurales sin alteraciones. Corazón aumentado de tamaño. Pericardio sin alteraciones. Grandes vasos mediastínicos de trayecto y calibre conservado. Placas de ateroma calcificadas en aorta, origen de troncos supraaórticos, anillo valvular aórtico y coronarias No se identifica linfonodos mediastínicos aumentados de tamaño. Cambios degenerativos multisegmentarios en el esqueleto torácico. Bocio nodular, con nódulo dominante de 16 mm. Pequeña hernia hiatal por deslizamiento. Sonda de gastrostomía con extremo distal en antro.

Impresión:
Examen sin evidencias de diseminación intratorácica de su patología de base. Bocio nodular, con nódulo dominante derecho.